INFORME DE TC DE TÓRAX

DESCRIPCIÓN DE HALLAZGOS:
Árbol tráqueo-bronquial principal permeable. Pulmones bien insuflados, sin imágenes de condensación ni nódulos. Enfisema centrolobulillar mayor en los lóbulos superiores. No se observa derrame pleural. No se observa linfonodos mediastínicos aumentados de tamaño. Corazón de tamaño normal. La aorta ascendente mide 41 mm y la descendente 30 mm. El tronco de la arteria pulmonar mide 32 mm. Cambios degenerativos de la columna dorsal. Foco denso de 11 mm en la plataforma superior del cuerpo vertebral D4, probablemente corresponde a islote de condensación. Como variante anatómica, se identifica os acromiale izquierdo.

IMPRESIÓN:
Enfisema pulmonar. Leve dilatación de la aorta ascendente. Aumento de calibre del tronco de la arteria pulmonar. Ateromatosis calcica de la aorta torácica.